TC de tórax

Descripción de hallazgos:
Árbol tráqueo-bronquial principal permeable. Bandas cicatriciales en lóbulo medio y lóbulo inferior izquierdo. Bronquiectasias cilíndricas en ambos lóbulos inferiores y lóbulo medio. Grandes vasos mediastínicos de trayecto y calibre normal. Aorta elongada, con calcificaciones parietales Pulmones bien insuflados, sin sombras de condensación. Quiste de 18mm de diámetro, de paredes finas, en segmento apicoposterior del lobulo superior izquierdo Nódulo calcificado de 2mm de diámetro, en segmento superior del lóbulo inferior derecho Dos nódulos de 2mm de diámetro, en segmento lingular. Derrame pleural laminar izquierdo No se observa linfonodos mediastínicos aumentados de tamaño. Corazón de tamaño normal. Osteopenia

Impresión:
Bronquiectasias. Pequeños nódulos pulmonares de naturaleza indeterminada Derrame pleural laminar izquierdo